Hallazgos: Válvula aórtica bicúspide funcional con extensas calcificaciones en todas sus valvas, especialmente en la del seno coronario izquierdo. El score de calcio de la válvula aórtica es de 7327,9 UA. El anillo mide 28 x 34 mm, la porción sinusal 32 x 34 x 35 mm, la unión sinotubular 26 x 27 mm y la aorta ascedente 28 x 28 mm. Aumento de tamaño de las cámaras izquierdas, con engrosamiento parietal del ventrículo hasta 18 mm en el septo y balonamiento del ápex. Aorta torácica y vasos supraaórticos de calibre y trayecto normales. No se observa calcificaciones en la aorta ascendente. Arterias subclavias permeables y de calibre normal. El origen de las arterias coronarias es normal. Tronco de la arteria pulmonar de 24 mm de diámetro. No se observan defectos de llene en las ramas principales, lobares ni segmentarias del árbol arterial pulmonar. Engrosamiento septal bilateral liso difuso y del intersticio axial. No se observa imágenes de condensación ni nódulos de carácter sospechoso. No se identifica derrame pleural ni neumotórax. Árbol traqueo-bronquial principal permeable con algunas secreciones en tráquea. No se observan linfonodos mediastínicos aumentados de tamaño. Esqueleto torácico sin lesiones traumáticas ni destructivas. Quiste hepático de 9 mm en el segmento VII.
Impresión: Signos de valvulopatía aórtica bicúspide. Dilatación de cámaras cardíacas izquierdas e hipertrofia del VI. Signos de edema pulmonar.